Hallazgos: Opacidad focal en vidrio esmerilado en el segmento apical del lóbulo superior derecho de aproximadamente 31 mm. de diámetro. Pequeños nódulos pulmonares calcificados de aspecto benigno. Dos pequeños nódulos de 3 mm. de diámetro en el segmento apical del lóbulo superior derecho de naturaleza indeterminada. Nódulo de 7.6 mm. de diámetro en el segmento basal lateral del lóbulo inferior derecho. Nódulo de 3 mm. de diámetro en el segmento basal posterior del lóbulo inferior izquierdo. Bronquiectasias cilíndricas en ambos lóbulos inferiores. Densidades centro-lobulillares mal definidas en ambos lóbulos inferiores, mayores a derecha, en relación a vía aérea pequeña ¿aspiración?. Calcificaciones parietales aórticas. Aorta de calibre normal. Dilatación del tronco de la arteria pulmonar (4 cm.). El árbol tráqueo bronquial principal se observa permeable. No se observa dilatación de las arterias bronquiales. No se observa linfonodos mediastínicos aumentados de tamaño. Engrosamiento concéntrico e irregular de las paredes del esófago distal.
Impresión: Etapificación Ca esofágico distal. Pequeños nódulos pulmonares no calcificados de aspecto indeterminado. Densidades centro-lobulillares en segmentos basales posteriores de los lóbulos inferiores posiblemente por aspiración. Dilatación del tronco de la arteria pulmonar ¿hipertensión pulmonar?.